Descripción de hallazgos:
Árbol traqueo-bronquial principal permeable, con menor engrosamiento de las paredes bronquiales y disminución de los tapones mucosos descritos previamente. Se han resuelto casi completamente las imágenes de condensación del LM y segmento lateral del lóbulo inferior derecho, con aparición de nuevos pequeños focos aislados de condensación marginados por vidrio esmerilado en los segmentos anterior y posterior del LSD y en el segmento anterior del LSI. También se constata regresión parcial de la condensación del segmento lingular inferior del LSI y de los focos peribronquiales bilaterales. Los nódulos centrolobulillares con configuración en “árbol en brote” bilaterales, mantienen similar distribución pero menor extensión, se han resuelto tapones mucosos en los segmentos basales de ambos lóbulos inferiores haciendo evidentes bronquiectasias cilíndricas. El nódulo cavitado apical del LSD, no muestra cambios. Superficies pleurales y pericárdica sin alteraciones. Corazón de leve mayor tamaño. Ateromatosis aórtica y de troncos supraaórticos, con leve dilatación de la aorta ascendente de hasta 40 mm, sin variaciones. Adenopatías mediastínicas subaórticas y paratraqueales inferiores de hasta 11 mm. Con el uso de contraste, también se han hecho evidentes adenopatías hiliares bilaterales de hasta 12 mm, las que no han variado significativamente. Esqueleto torácico sin lesiones destructivas ni infiltrativas evidentes.

Impresión:
Significativa regresión de los focos de condensación y de los signos de bronquiolitis infecciosa previamente descritos, con aparición de pequeños nuevos focos de condensación en lóbulos superiores. Bronquiectasias difusas de predomino en lóbulos inferiores. Adenopatías mediastínicas e hiliares sin variaciones.